TC DE TÓRAX
DESCRIPCIÓN DE HALLAZGOS: Vía aérea principal permeable. No se observa focos de condensación ni nódulos pulmonares de aspecto sospechoso. Leve engrosamiento del intersticio axial y septal liso bilateral, con algunos focos de vidrio esmerilado peribroncovasculares aislados. No se observa derrame pleural. Grandes vasos mediastínicos con dilatación de la arteria pulmonar hasta 34 mm y calcificaciones aórticas, así como en troncos supraaórticos. Corazón aumentado de tamaño a expensas de las cámaras izquierdas. Densas calcificaciones en el anillo mitral y en los velos de la válvula aórtica, no se observa derrame pericárdico. No se observan linfonodos mayores de 10 mm. Pequeña hernia hiatal por deslizamiento. Sin lesiones óseas de carácter agresivo. Pequeñas calcificaciones hepáticas y esplénicas. Pequeños nódulos hipodensos corticales en el riñón derecho, posiblemente quistes.
IMPRESIÓN: Algunos signos de edema pulmonar. Dilatación de la arteria pulmonar y de las cámaras cardíacas izquierdas. Ateromatosis aórtica. Pequeña hernia hiatal.